HALLAZGOS: Vía aérea principal permeable. Extensas opacidades en vidrio esmerilado parcheados que compromete de todos los lóbulos pulmonares y muestra distribución predominante periférica. Estas opacidades se asocian a engrosamiento septal liso, determinando un aspecto “en empedrado”. Bandas parenquimatosas subpleurales en la periferia de ambos lóbulos inferiores y algo menores en lóbulos superiores y regiones medias. Nódulo pulmonar de 7 mm en el segmento basal posterior del LII (imagen 203). Derrame pleural laminar bilateral. Grandes vasos mediastínicos de trayecto habitual. Ateromatosis calcificada aórtica y de vasos supraaórticos. Corazón de tamaño normal. No se observa derrame pericárdico. Calcificaciones en el plano valvular mitral. Linfonodos mediastínicos de tamaño normal. No se observa lesiones óseas de aspecto agresivo. Desviación escoliótica dorsolumbar de convexidad izquierda. Pequeña hernia hiatal. Algunas calcificaciones en tejido mamario derecho. En segmentos visibles del abdomen se aprecia esteatosis hepática, ausencia de la vesícula biliar y dilatación de la vía biliar extrahepática, que mide 12 mm en el conducto hepático común.
IMPRESIÓN: Hallazgos altamente sugerentes de neumonía COVID 19. Nódulo pulmonar en LII, inespecífico en ausencia de factores de riesgo. Derrame pleural bilateral laminar. Ateromatosis aórtica y de vasos supraaórticos. Hernia hiatal. Esteatosis hepática. Dilatación de la vía biliar.